TOMOGRAFÍA COMPUTADA DE TÓRAX
HALLAZGOS: Se logra adecuada opacificación de arteria pulmonar y sus ramas principales. Se observan defectos de llene para arterias del lóbulo superior, lóbulo medio y central para segmentos basales de lóbulo inferior derecho. Se identifica una pequeña condensación basal posterior izquierda sugerente de un infarto. Fenómenos hipoventilatorios bibasales. El tronco de la arteria pulmonar mide 28 mm. La relación ventrículo derecho, ventrículo izquierdo es mayor a 1. La aorta torácica ascendente mide 35 mm. Vía aérea principal permeable. No se observa derrame pleural ni derrame pericárdico. No se identifica linfonodos mediastínicos mayores de 10 mm. Fenómenos degenerativos en columna dorsal.
IMPRESIÓN: Tromboembolismo pulmonar. Signos de sobrecarga ventricular derecha. Pequeña condensación basal izquierda sugerente de un infarto..